TC de tórax

Hallazgos:
Examen técnicamente adecuado, con buena opacificación de la arteria pulmonar y sus ramas. No se observan defectos de llene en el árbol arterial pulmonar compatibles con trombos. Tronco de la arteria pulmonar de 27 mm de diámetro. Aumento del tamaño cardíaco a expensas de cavidades izquierdas. Relación VD/VI < 1. Algunas calcificaciones coronarias. No se observa derrame pericárdico. Grandes vasos mediastínicos sin alteraciones. Placas ateromatosas parcialmente calcificadas en aorta y troncos vasculares supraaórticos. Dispositivo de marcapasos en región pectoral izquierda con electrodos con extremos distales en aurícula y ventrículo derechos. Adenopatía prevascular de 15 x20 mm. Linfonodos prevasculares epipericárdico derecho y algunos retrocrurales de 6 mm. No se aprecia derrame pleural. Árbol traqueo-bronquial principal permeable. Pulmones sin imágenes de condensación. Nódulo pericisural derecho en LM de 5 mm, inespecífico. Blandas atelectásicas en ambas bases pulmonares y diminución de volumen. Aplastamiento del cuerpo vertebral de T12. Hemangioma en cuerpo vertebral L1.

Impresión:
Examen sin evidencias de tromboembolismo pulmonar. Ateromatosis aortocoronaria. Cardiomegalia, con crecimiento de cavidades izquierdas. Fractura por aplastamiento del cuerpo vertebral de T12.